Informe de TC de tórax
Descripción de hallazgos: Vía aérea central permeable. Traqueostomía y tubo endotraqueal bien posicionados. Escaso contenido endoluminal en bronquios segmentarios izquierdos. Persiste extenso neumotórax bilateral, de mayor cuantía que en examen del 29 de Mayo del 2013. Tubos pleurales a cada lado, uno de ellos con extremo hacia superior y otro hacia posterior. Condensación izquierda sin cambios. Se ha expandido parcialmente el lóbulo inferior derecho, persistiendo áreas de relleno alveolar principalmente en el segmento basal anterior. Hay leve disminución de las imágenes quísticas alargadas de ambos pulmones distribuidas principalmente en los segmentos anteriores. No se observa derrame pleural. Grandes vasos mediastínicos de trayecto conservado. Adenopatías mediastínicas y cervicales bilaterales sin cambios significativos. Corazón de tamaño normal. Catéter venoso derecho con extremo en vena cava superior. Sonda enteral con extremo infradiafragmático.
Impresión diagnóstica: Neumotórax bilateral de mayor cuantía que en examen previo. Focos de condensación izquierdos sin cambios. A derecha con reexpansión y regresión parcial de la condensación del lóbulo inferior. Imágenes quísticas pulmonares bilaterales probablemente secundarias a barotrauma de leve menor cuantía que en examen previo.